TC de tórax

Hallazgos:
Arbol tráqueo bronquial principal permeable. Grandes vasos mediastínicos de calibre y trayecto conservado. Pulmones bien insuflados, sin imágenes de condensación. No se observa derrame pleural ni neumotórax. Persiste opacidad nodular en vidrio esmerilado de 7 mm. en el lóbulo inferior izquierdo, sin variaciones significativas en comparación a examen previo. Ha aparecido un nuevo nódulo sólido de 4.5 mm. de diámetro mayor en el segmento posterior del lóbulo inferior derecho. Y un grupo de opacidades en arbol en brote en segmento medial del LID, no evidentes en estudio previo. Persisten las adenopatías retrocrurales, actualmente impresionan aumentadas en número y en tamaño, llegando a medir la más grande hasta 14 mm. Persiste adenopatía cervical inferior izquierda de leve menor tamaño en comparación a estudio previo, actualmente mide 22 mm. de diámetro (antes media 25 mm.), y un rupo de adenopatias dorsales altas izquierdas sin cambios. Corazón de tamaño normal. Reservorio de quimioterapia ingresando por tronco venoso braquio cefálico izquierdo y con su extremo distal a nivel de la vena cava superior derecha.

Impresión diagnóstica:
Control de Ca de colon en etapa IV. Persisten adenopatías retrocrurales actualmente de mayor número y tamaño que en examen previo. Adenopatías cervical inferior izquierdas, que impresionan de menor tamaño que en examen previo. Persiste opacidad nodular en vidrio esmerilado en el lóbulo inferior izquierdo, sin variaciones respecto a examen previo. Aparición de pequeño nódulo sólido y foco en árbol en brote, con aspecto de implantes, en lóbulo inferior derecho.